Descripción de hallazgos: Árbol traqueo-bronquial principal permeable. No se observan imágenes de condensación ni nódulos sospechosos. Superficies pleurales y pericardio sin alteraciones. Corazón y grandes vasos mediastínicos sin variaciones. Trombosis de la vena yugular interna izquierda y tronco braquiocefálico, de aspecto antiguo, con circulación colateral, sin cambios. Catéter con reservorio en región supraclavicular derecha, con extremo en VD. Masa con densidad de partes blandas en el mediastino anterior similar tamaño respecto a examen previo. Existe otro tejido con densidad de partes blandas hacia caudal y en estrecho contacto con el pericardio, que tampoco presenta variaciones significativas. No hay evidencias de invasión a las estructuras adyacentes. No se observan linfonodos mediastínicos aumentados de tamaño. Adenopatía hiliar derecha de menor tamaño. Resto sin cambios.
Impresión diagnóstica: Control de masa mediastínica anterior, sin cambios significativos respecto a examen previo. Resto sin cmabios significativos.